Descripción de hallazgos:
Se obtiene contraste adecuado de la arteria pulmonar y sus ramas. Tronco de la arteria pulmonar de calibre normal. No se observa defecto de llene sugerente de trombo. Corazón de tamaño normal. Relacion VD/VI igual a 1. Dilatación de la aorta ascendente, alcanza un diámetro de aproximadamente 4,2 cm, Árbol tráqueo-bronquial principal permeable. Pulmones bien insuflados, sin sombras de condensación ni nódulos. No se observa derrame pleural. No se observa linfonodos mediastínicos aumentados de tamaño.

Impresión:
Aneurisma de la aorta ascendente.